Tomografía computada de tórax
Descripción de hallazgos: Tráquea y bronquios permeables, de calibre normal. Enfisema pulmonar de predominio centrolobulillar, moderado. En el lóbulo superior izquierdo se observa una masa periférica con amplio contacto con la pleura, que mide 4,4 x 3,5 cm de diámetro, de contorno lobulado, homogénea sin uso de contraste endovenoso y que se asocia engrosamiento pleural adyacente. Presenta una pequeña prolongación hacia inferior de aspecto nodular. La pared torácica es parcialmente evaluable en este examen, sin embargo no hay evidentes signos de invasión. La estructura ósea adyacente se observa de morfología y densidad normal. Nódulo pulmonar derecho en el lóbulo inferior de 6 mm que estaba presente en el estudio anterior. No se observa derrame pleural. Grandes vasos del mediastino de calibre conservado. Placas de calcio la pared aórtica. No se observan linfonodos mediastínicos aumentado de tamaño.
Impresión diagnóstica: Corazón de tamaño normal. Cambios quirúrgicos en el mediastino anterior. No se observan adenopatías supraclaviculares. Lesión lítica del cuerpo vertebral de T4 que compromete el canal raquídeo. Impresión: Masa en el lóbulo superior izquierdo de aspecto neoplásico. Metástasis vertebral. Adenopatías hiliares izquierdas. Enfisema pulmonar.